TC de tórax
Hallazgos: Examen técnicamente adecuado, con buena opacificación de la arteria pulmonar y sus ramas. No se observan defectos de llene en el árbol arterial pulmonar compatibles con trombos. Tronco de la arteria pulmonar discretamente aumentado de tamaño, mide hasta 32 mm. Corazón aumentado de tamaño. Aorta ascendente levemente dilatada, mide hasta 44 mm, con algunas placas de ateroma parcialemnte calcificadas, sin cambios. Marcapaso unicameral en hemitórax izquierdo, con electrodo con extremo distal en ventrículo derecho. No se observan linfonodos mediastínicos aumentados de tamaño. Superficies pleurales y pericardio sin alteraciones. Ha aparecido atelectasia de los segmentos basales del lóbulo inferior izquierdo y parcial del superior del mismo lóbulo, con contenido mucoso intrabronquial y algunas imágenes de relleno alveolar en este último segmento. Enfisema centrolobulillar leve en lóbulo superior e inferior a derecha, sin cambios significativos. Nódulos en vidrio esmerilado y otros con morfología en árbol en brote en el segmento apicoposterior del lóbulo superior izquierdo y lingular, sugerente de compromiso inflamatorio infeccioso. Fractura por apalstamiento con acuñamiento anterior de T6, sin cambios.
Impresión: Examen sin evidencias de tromboembolismo pulmonar. Aumento de calibre de tronco de arteria pulmonar y aorta ascendente, sin cambios significativos. Nódulos pulmonares con morfología de árbol en brote en lóbulo superior izquierdo, sugerente de compromiso inflamatorio infeccioso. Atelectasia del lóbulo inferior izquierdo. Leve enfisema centrolobulillar a derecha. Fractura por aplastamiento de cuerpo vertebral T6.